Hallazgos: Tráquea y bronquios principales permeables. Ascenso del hemidiafragma izquierdo. No se identifica imagen de condensación. Nódulos pulmonares de 3 mm (imagen 70) en el segmento apical del lóbulo superior derecho y en el segmento basal anterior del lóbulo inferior derecho (imagen 252). Nódulo de 5 mm en la língula (imagen 198), sin cambios. Otros pequeños nódulos menores de 3 mm en el lóbulo superior derecho, estables. No han aparecido nuevos nódulos pulmonares. Enfisema centrolobulillar aislado. Pequeño engrosamiento pleural con una calcificación puntiforme, de 7 mm de espesor en segmento basal posterior del lóbulo inferior izquierdo (imagen 233), sin cambios. No se aprecia derrame pleural ni pericárdico. Corazón de tamaño conservado. Grandes vasos mediastínicos de trayecto y calibre normales. Ateromatosis aórtica. No se identifica linfonodos mediastínicos aumentado de tamaño. En particular no se aprecia linfonodo hiliar derecho ni adenopatía paraesofágica, presentes en estudio previo. Elementos de sutura en esófago distal en relación a esófago-yeyuno anastomosis. Esqueleto torácico sin lesiones de aspecto agresivo. Secuelas de fracturas costales izquierdas.
Impresión: Pequeños nódulos pulmonares de naturaleza indeterminada y engrosamiento pleural focal izquierdo, sin cambios significativos. Resolución de la adenopatía hiliar derecha. Ateromatosis aortica. Mínimo enfisema pulmonar.